Descripción de hallazgos:
Traquea y bronquios principales permeables. Campos pulmonares bien expandidos sin condensaciones . Arteria pulmonar principal de calibre normal permeable. Defectos de llene en ramas del lóbulo inferior izquierdo para segmentos basal medial y basal anterior. No se observa derrame pleural. Corazón de tamaño normal. No hay derrame pericardio . Hígado de forma tamaño y densidad conservada, no se observan lesiones focales. Venas porta y suprahepáticas permeables. Vesícula biliar contenido homogéneo hipodenso. Vía biliar de calibre normal. Riñones de forma y tamaño normal sin hidronefrosis. Páncreas, bazo y suprarrenales de forma, tamaño y densidad normales. Aorta y cava permeables y de calibre normal. Variante anatómica cava izquierda persistente. Leve cantidad de líquido libre en pelvis. Marco cólico , asas de intestino delgado sin alteraciones. Estomago parcialmente distendido sin alteración evidente. Útero con dispositivo anticonceptivo en su interior. anexos normales. Vejiga contenido hipodenso homogéneo.

Impresión diagnóstica:
Tromboembolismo pulmonar de segmentarias de lóbulo inferior izquierdo.